Informe de TC de tórax

Hallazgos:
Árbol tráqueo-bronquial principal permeable. Grandes vasos mediastínicos de trayecto y calibre normal. Pulmones bien insuflados, sin sombras de condensación. Bula apical derecha de 3.8cm. Enfisema paraseptal y centrolobulillar. Se compararon los nódulos pulmonares de mayor tamaño ubicados en los siguientes segmentos: Actual (mm) Septiembre (mm) Medial del lóbulo medio 9.6 9.3 Lateral del lóbulo inferior derecho 13.2 13.4 Superior del lóbulo inferior derecho 6.1 6.2 Posterior del lóbulo inferior izquierdo 9 8.9 El resto de los nódulos visibles aún están presentes. No han aparecido otros nódulos. Enfisema pulmonar paraseptal y centrolobulillar. Actualmente se observa algunas opacidades nodulares y en vidrio esmerilado en segmento posteriores de ambos LI, mayor a izquierda. No se observa derrame pleural. Adenopatias mediastínicas (ventana aorto pulmonar, subcarinales) e hiliares. Corazón de tamaño normal. Lesión lítica del arco anterior de la tercera costilla que expande la cortical, sin variaciones.

Impresión:
Control de Ca renal metastásico. Nódulos pulmonares y adenopatías mediastínicas estables. Lesión lítica de la tercera costilla. Las alteraciones visualizadas en lóbulos inferiores sugieren cuadro infeccioso intercurrente. Se sugiere control. Enfisema paraseptal y centrolobulillar.